Tomografía computada de tórax
Antecedentes clínicos: Síndrome mielodisplásico. Síncope. Obs tromboembolismo pulmonar.
Hallazgos: En el territorio vascular pulmonar no se observan defectos de llene que sugieran trombos. El tronco de la arteria pulmonar de calibre conservado. Corazón de tamaño normal, sin signos sobrecarga derecha. Leve cantidad de líquido pericárdico con Endoprótesis de la válvula aórtica bien posicionada. Placas de ateroma en la pared aórtica, troncos supraaórticos y en arterias coronarias. Tráquea y bronquios permeables. Engrosamiento de paredes bronquiales. No se observan focos de condensación. Opacidades hipoventilatorias posteriores bilaterales. Superficies pleurales normales. Estructura ósea sin lesiones. Fracturas costales derechas antiguas.
Impresión diagnóstica: Examen sin hallazgos sugerentes de tromboembolismo pulmonar. Leve derrame pericárdico.